Descripción de hallazgos:
Traquea y bronquios principales permeables y de calibre normal. No se observan focos de condensación, nódulos ni signos de enfermedad intersticial. Superficies pleurales normales. Grandes vasos de configuración y calibre conservado. Corazón de tamaño normal. No se observa linfonodos hiliares o mediastínicos aumentados de tamaño. Estructura ósea de aspecto normal.

Impresión:
Examen sin hallazgos significativos.